Descripción de hallazgos: Árbol tráqueo-bronquial principal permeable. No se observa imágenes de condensación. Pequeño nódulo pulmonar subpleural de 2 mm en segmento anterior del lóbulo superior derecho. No se observa derrame pleural. Grandes vasos mediastínicos de trayecto y calibre normales. Linfonodos mediastínicos de tamaño normal. Linfonodo hiliar derecho de 7 mm. Corazón de tamaño normal. Pequeña hernia diafragmática posterior derecha con contenido adiposo.
Impresión diagnóstica: Examen sin hallazgos significativos.